Informe de TC de tórax
Hallazgos: Examen técnicamente adecuado, con buena opacificación de la arteria pulmonar y sus ramas. No se observa defectos de llene sugerentes de trombos. Tronco de la arteria pulmonar mide 28 mm. Grandes vasos mediastínicos de trayecto y calibre normal. Ateromatosis cálcica aórtica y supraaórtica. Cámaras cardíacas de tamaño normal, con relación VD/VI < a 1. Calcificaciones coronarias. Pericardio fino. Superficies pleurales sin alteraciones. Ha aparecido extenso neumomediastino que diseca los compartimentos anterior, medio y posterior, extendiéndose a craneal por el espacio carotídeo derecho y retrofaríngeo, y a distal rodeando ambos hilios y el pericardio hasta alcanzar el hiato diafragmático del esófago. Vía aérea central permeable. Leve dilatación de la tráquea y bronquios fuentes, sin pérdida de su morfología. Engrosamiento y dilatación bronquial difusa. Escasas secreciones traqueales bajas. Persiste el retículo y las bronquiectasias por tracción con gradiente apico-basal, sin identificar áreas claras de panalización. Destaca el compromiso del aspecto anterior de lóbulos superiores, mayor a izquierda. Han disminuido en extensión y densidad los focos de condensación y en vidrio esmerilado visualizados previamente. Leve enfisema pulmonar estable. No se observa lesiones óseas de aspecto agresivo.
Impresión: Sin evidencia de tromboembolismo pulmonar. Ha aparecido extenso neumomediastino que se extiende disecando espacios cervicales, según lo descrito. Regresión significativa de los focos de condensación y áreas en vidrio esmerilado compatibles con neumonía multifocal. Estabilidad de enfermedad pulmonar intersticial difusa fibrosante. Resto sin cambios significativos que consignar.